Informe de TC de tórax
Hallazgos: Árbol traqueobronquial principal permeable. Bandas parenquimatosas pulmonares retráctiles en lóbulos superiores y lóbulo medio, sin cambios significativos. Opacidades en vidrio esmerilado en lóbulos inferiores, más acentuadas en segmento basal posterior del lóbulo inferior derecho, y que persisten de la adquisición en decúbito prono, no presentes en el estudio previo. No se observa focos de condensación ni nódulos de carácter sospechoso. No se identifica derrame pleural ni neumotórax. Superficies pleurales y pericardio sin alteraciones. Corazón de tamaño normal. Disminución de calibre de las venas yugular interna y subclavia izquierdas, sin cambios. El resto de los grandes vasos mediastínicos de calibre y trayecto normales, con placas de ateroma calcificadas en aorta, origen de vasos supraaórticos y arterias coronarias. Los linfonodos del grupo paraaórtico y subaórtico, descritos en el examen previo, impresionan de similar tamaño. Linfonodo paratraqueal superior derecho de leve mayor tamaño, mide 7 mm de eje menor (previo 4 mm). No se observa linfonodos mediastínicos ni hiliares mayores de 10 mm. Tejido con densidad de partes blandas de la pared torácica anterior mal delimitado, que se asocia a engrosamiento del plano cutáneo a este nivel y a lesiones líticas de aspecto caudal del cuerpo del esternón, que ha aumentado en extensión respecto a estudio previo. Signos de mastectomía bilateral.
Impresión diagnóstica: Control de cáncer de mama, con compromiso óseo y de partes blandas de la pared torácica anterior, posiblemente secundario a radioterapia, mayor que en examen previo. Cambios post actínicos pulmonares en lóbulos superiores y lóbulo medio. Aparición de vidrio esmerilado en lóbulos inferiores, que puede ser origen inflamatorio. Ateromatosis aortocoronaria.